HALLAZGOS:
Examen limitado por artefacto por movimiento respiratorio. Árbol traqueo-bronquial principal permeable. Focos de condensación en los segmentos ápico-posterior, anterior y lingular del lóbulo superior izquierdo, asociado a algunas áreas en vidrio esmerilado peribroncovasculares. El foco del segmento anterior presenta una pequeña imagen aérea de 5 mm. No se observa nódulos mayores de 5 mm. Leve neumotórax izquierdo y moderado neumomediastino. Acentuado enfisema de las partes blandas cervicales, con extensión a región pectoral, torácica anterolateral y dorsal izquierdas. Derrame pleural bilateral, moderado a izquierda y leve a derecha, con densidad de agua, asociado a atelectasias pasivas de los lóbulos inferiores. Corazón de tamaño normal. No se observa engrosamiento ni derrame pericárdico. Grandes vasos mediastínicos de trayecto y calibre conservados. Catéter venoso subclavio izquierdo con extremo distal en vena cava superior. Tubo de drenaje pleural izquierdo con extremo distal en el tercio medio del tórax, en de espacio pleural paracardiaco. Fractura conminuta del tercio distal de la clavícula izquierda, desplazada. No se identifica otras fracturas. Entre el primer arco costal izquierdo y el cartílago costal existe una separación de aproximadamente 5,5 mm, ocupada por gas.

IMPRESIÓN DIAGNÓSTICA:
Focos de condensación y opacidades en vidrio esmerilado izquierdos en las localizaciones descritas, probablemente focos contuso - hemorrágicos pulmonares, con pequeña cavitación del foco del segmento anterior. Derrame pleural leve a derecha y moderado a izquierda. Leve neumotórax izquierdo y moderado neumomediastino. Acentuado enfisema de las partes blandas cervicales y torácicas anterolaterales. Fractura conminuta de clavícula izquierda desplazada y signos de disyunción de la unión costocondral del 1er arco costal izquierdo.